Tomografía computada de tórax

Hallazgos:
Árbol traqueo-bronquial principal permeables No se observa imágenes de condensación. Pequeño nódulo de 2 mm, en el segmento anterior del lóbulo superior derecho (imagen 198) No se observa derrame pleural ni pericardico. Corazón de tamaño normal. Grandes vasos mediastínicos de trayecto y calibre conservados. Placa cálcica en el territorio coronario izquierdo. No se observa linfonodos mediastínicos, hiliares ni supraclaviculares aumentados de tamaño. Esqueleto torácico sin lesiones traumáticas ni infilitrativas.

Impresión diagnóstica:
Pequeño nódulo pulmonar derecho, de aspecto inespecífico.